TC de tórax
Hallazgos: Tráquea y bronquios principales permeables y de calibre normal. En el parénquima se observan múltiples nódulos pequeños de predominio en las regiones superiores y de distribución difusa, de hasta 5 mm de diámetro, lo que es compatible con una silicosis. En el lóbulo superior izquierdo, se observa leve disminución de volumen y aglutinación de estructuras broncovasculares, lo que puede corresponder a cambos cicatriciales o a imagen inicial de una fibrosis masiva progresiva. Grandes vasos de configuración y calibre conservado. Ateromatosis aórtica y de arterias coronarias. Corazón de tamaño normal. En el mediastino y las regiones hiliares los linfonodos son prominentes, todos ellos menores de 1 cm de diámetro. No se observan masas mediastínicas. En especial en la ventana aortopulmonar no se visualizan alteraciones. Nódulos tiroídeos bilaterales, el mayor de ellos de 1.5 cm ubicado en el lóbulo izquierdo. Glándulas suprarrenales normales.
Impresión: Hallazgos compatibles con silicosis. Ateromatosis aórtica y de arterias coronarias. Nódulos tiroídeos.